Tomografía computada de tórax
Descripción de hallazgos: Tráquea y bronquios principales permeables. No se observan imágenes de condensación ni nódulos sospechosos. Tenues opacidades centrolobulillares en lóbulos superiores consistente con bronquiolitis respiratoria. Leve enfisema centroacinar y paraseptal de predominio en lóbulos superiores. Algunas áreas de atrapamiento aéreo en el pulmón izquierdo. Pericardio sin alteraciones. No se observa derrame pleural. Grandes vasos mediastínicos de calibre y trayecto normales. Placas hipodensas con escasas calcificaciones en aorta y vasos supraaórticos. Corazón de tamaño normal. No se observan linfonodos mediastínicos aumentada de tamaño. Esqueleto torácico sin lesiones de aspecto destructivo ni infiltrativas evidentes. Glándula tiroides de tamaño conservado, con extensión retro esofágica (Lóbulo de Zuckerkandle) a derecha.
Impresión: Sin evidencia de diseminación de primario conocido. Mínimo enfisema y signos de bronquiolitis respiratoria.